TC DE TÓRAX
DESCRIPCIÓN DE HALLAZGOS: Árbol traqueo bronquial principal permeable. Parénquima pulmonar con patrón reticular, engrosamiento septal y vidrio esmerilado, asociado a algunas áreas de panalización y bronquiectasias por tracción, de predominio periférico y con gradiente ápico basal. Enfisema paraseptal apical bilateral. No se observan zona de atrapamiento aéreo. Superficies pleurales sin alteraciones. No se observa derrame pleural. Grandes vasos mediastínicos de calibre normal. Corazón de tamaño normal. Pericardio sin alteraciones. Numerosos linfonodos mediastínicos, no mayores a 10 mm. Esqueleto torácico sin alteraciones. Pequeño cálculo renal izquierdo de 3 mm.
IMPRESIÓN: Enfermedad pulmonar intersticial, asociado a colagenopatia, con leve progresión fibrótica con respecto a examen previo.